Tomografía computada de tórax
Descripción de hallazgos: Aún son visibles linfonodos mediastínicos levemente aumentados de tamaño, si bien han disminuido respecto al estudio previo, a modo de ejemplo linfonodo subcarinal, actualmente tiene un diámetro corto de 10 mm. No se observan nuevas adenopatías. La tráquea y los bronquios principales son permeables. Persiste signos de una enfermedad pulmonar difusa de patrón predominante reticular periférico de predominio basal con escasos quistes subpleurales y sin panalización, no ha variado respecto a control previo. No han aparecido nódulos pulmonares sospechosos, masas. Persiste atelectasia cicatricial del lóbulo medio y parcial de la língula. La aorta y la arteria pulmonar son de calibre normal, calcificaciones parietales aórticas. Corazón de tamaño normal.
Impresión: Disminución de tamaño de adenopatía mediastínica. Enfermedad pulmonar intersticial con elementos de fibrosis con patrón no consistente con UIP, estable.